Informe de TC de tórax
Hallazgos: Árbol traqueo bronquial principal de calibre conservado. Traqueocele de 12 mm de diámetro en el aspecto posterolateral derecho de la traquea proximal. Existen áreas parchadas de consolidación perifericos y vidrio esmerilado de predominio subpleural en el tercio superior de ambos campos pulmonares. Lo anterior se asocia a bronquiolectasias por tracción y retículo intra lobulillar. No se identifica derrame pleural ni neumotórax. Aorta torácica, arteria pulmonar y tronco pulmonares supra aórticos de calibres conservados y permeables. Corazón de tamaño normal, no se observa derrame pericárdico. No se identifican linfoadenopatías mediastínicas.
Impresión diagnóstica: Áreas de consolidación pulmonar bilateral de distribución periferica y predominio en lóbulo superiores. Considerar entre los diagnosticos diferenciales neumonia eosinofila crónica y neumonia criptogenica organizada.